Informe de TC de tórax
Hallazgos: En el lecho tiroideo se observa imagen de partes blandas de contorno mal definido, mayor a izquierda concordante con el antecedente de recidiva de un CA papilar tiroideo, que se asocia a disminución de un 50% del lúmen de la traquea, con un diámetro mínimo en el plano transversal de 8 mm. En el bronquio segmentario medial del lóbulo medio se identifica un nódulo de 17 x 15 mm que capta contraste, con algunas calcificaciones puntiformes que obstruyen en parte importante el lumen bronquial. Se identifican otros nódulos sólidos en relación a bronquios segmentarios, de hasta 7 mm que ocupan parcialmente el lumen bronquial. Estos se ubican en segmento lateral del lóbulo medio, en el segmento posterior del lóbulo superior izquierdo. Además se observan nódulos en el parénquima entre 2 y 6 mm, más numerosos en el pulmón derecho con tendencia a una distribución peirlinfática que coexisten con nódulos cisurales y pleurales bilaterales. No se observan focos de condensación. No se identifica derrame pleural ni neumotórax. Grandes vasos mediastínicos de trayecto y calibre normales. Discreta cantidad de líquido pericárdico. Cámaras cardíacas de tamaño normal. Adenopatías mediastínicas no calcificadas en situación paratraqueal derecha hiliar bilaterales, subcarinal y paraesofágica. La mayor de ellas mide 16 mm y se encuentra en posición paratraqueal derecha. Ateromatosis calcificada de arco aórtico, coronarias y algunas ramas principales de ésta. Adenopatía supraclavicular izquierda de 12 mm.
Impresión: Recidiva de CA papilar tiroideo. Estenosis traqueal a la altura del lecho tiroideo operado. Nódulos endobronquiales, pulmonares y pleurales bilaterales que impresionan corresponder a una enfermedad metastásica. Adenopatías mediastínicas, hiliares y supraclavicular izquierda.